INFORME DE TC DE TÓRAX
DESCRIPCIÓN DE HALLAZGOS: Examen técnicamente adecuado, con buena opacificación de la arteria pulmonar y sus ramas. No se observan defectos de llene en el árbol arterial pulmonar compatibles con trombos. La aorta ascendente mide 33 m y el tronco de la arteria pulmonar mide 29 mm. Cámaras cardiacas aumentadas de tamaño, con adecuada relación VD/VI < 1. Reflujo venoso a nivel de las venas hepáticas. Grandes vasos mediastínicos sin alteraciones. Adenopatías hiliares derechas de hasta 19 mm. A nivel del mediastino los Linfonodos son menores a 10 mm, el mayor de ellos paratraqueal inferior derecho de 9 mm. Superficies pleurales y pericardio sin alteraciones. Árbol traqueo-bronquial principal permeable. Múltiples nódulos sólidos de parénquima pulmonar, distribuidos en forma azarosa bilateral. El mayor de ellos mide 30 mm en el segmento superior del lóbulo inferior derecho. Derrame pleural bilateral, de predominio basal derecho, con una pequeña atelectasia subsegmentaria pasiva basal derecha. Destaca nódulo pleuropulmonar basal izquierdo, que pudiera estar en contexto de invasión pleural secundaria. Esqueleto torácico sin lesiones traumáticas ni infiltrativas evidentes. Marcapasos bicameral con electrodos en aurícula y ventrículo derecho. Ausencia de mama izquierda.
IMPRESIÓN: Examen sin evidencias de tromboembolismo pulmonar. Múltiples nódulos pulmonares bilaterales, Considerar origen metastásico. Derrame pleural bilateral, de predominio a derecha.Nódulo pleuropulmonar basal izquierdo, que podría corresponder a compromiso pleural secundario. Adenopatías hiliares derechas. Cardiomegalia.